TC de tórax
Descripción de hallazgos: Árbol tráqueo-bronquial principal permeable, con tubo endotraqueal a 67 mm de la carina. Grandes vasos mediastínicos sin cambios. El líquido descrito en mediastino anterior, es de menor cuantía que en examen previo, persistiendo los cambios inflamatorios adyacentes. No han aparecido colecciones delimitadas. Mínimo neumomediastino. Ha aparecido neumotorax laminar apical derecho. El derrame pleural bilateral, ha disminuido levemente de cuantía, especialmente a izquierda. Persisten las atelectasias bibasales. Se han instalado dos tubos de drenaje pleural, los que ingresan por la pared costal anterolateral derecha y presentan sus extremos distales a nivel del segmento posterior del lóbulo superior derecho. Leve enfisema de partes blandas en relación a pleurostomías. Sonda enteral con su extremo distal en fondo gástrico. No se observa linfonodos mediastínicos aumentados de tamaño. Corazón de tamaño normal. Drenaje cervical anterior.
Impresión: Leve cantidad de líquido en mediastino anterior y derrame pleural bilateral de menor cuantía. Neumotórax laminar apical derecho y mínimo neumomediastino.